DESCRIPCIÓN DE HALLAZGOS:
Árbol tráqueo-bronquial principal permeable. Grandes vasos mediastínicos de calibre normal. Calcificaciones parietales en arco aortico y aorta descendente. Pulmones con bandas atelectásicas en ambas bases pulmonares. Nódulos de 2mm en segmento apical LSD, dos de 4mm en segmento anterior LSD, de 5mm subpleural en LM y de 2mm en segmento basal lateral de LII. No se observa derrame pleural. No se observa linfonodos mediastínicos aumentados de tamaño. Linfonodos axilares de hasta 13 mm a derecha Corazón de tamaño normal.

IMPRESIÓN:
Pequeños nódulos pulmonares de naturaleza indeterminada. Ateromatosis aortica. Adenapatia axilar derecha.